TC de tórax

Descripción de hallazgos:
Han aparecido cuatro pequeños nódulos pulmonares. Uno de 3 mm en el segmento superior del lóbulo inferior izquierdo, uno de 4 mm en el segmento basal posterior del lóbulo inferior izquierdo, uno de 2 mm de diámetro en el segmento lateral del lóbulo medio y uno de 2 mm en el segmento medial del lóbulo medio. Nódulo de 3 mm de diámetro en el segmento anterior del lóbulo superior derecho sin cambios con respecto a tomografía previa. El árbol traqueobronquial principal se observa permeable. Las estructuras vasculares mediastínicas no presentan alteraciones. Cámaras cardiacas de tamaño normal.

Impresión:
Nódulos pulmonares de aparición reciente. Pequeño nódulo pulmonar de naturaleza indeterminada en el lóbulo superior derecho sin cambios.